TC de tórax
Hallazgos: Examen técnicamente adecuado, con buena opacificación de la arteria pulmonar y sus ramas. No se observan defectos de llene en el árbol arterial pulmonar compatibles con trombos. Tronco de la arteria pulmonar mide 30 mm de diámetro. Cardiomegalia global. Grandes vasos mediastínicos de trayecto conservado. Placas calcificadas marginales aórticas. No se observan linfonodos mediastínicos aumentados de tamaño. No se observa derrame pleural ni pericárdico. Árbol traqueobronquial principal permeable. Atelectasias subsegmentarias bibasales, de la língula y lóbulo medio. No se observan focos de condensación ni nódulos pulmonares mayores de 5 mm. Esqueleto torácico sin evidencia de lesión infiltrativa ni traumática. Bocio multinodular. Hernia diafragmática posterior izquierda, con contenido adiposo. Nódulo mamario derecho, parcialmente calcificado. Lesión exofítica renal derecha parcialmente 27 mm, de aspecto quístico.
Impresión: Examen sin evidencias de tromboembolismo pulmonar. Atelectasias subsegmentarias bilaterales. Cardiomegalia global. Ateromatosis aórtica. Bocio multinodular. Nódulo mamario derecho. Lesión de aspecto quística renal derecha.